TC DE TÓRAX
HALLAZGOS: Dehisencia de la esternotomía media, apreciándose externa colección líquida en relación a ella la que se prolonga tanto hacia las partes blandas pre-esternales y como hacia posterior hacia el espacio mediastínico pre-vascular. Dicha colección tiene una pared bien definida y tiene una extensión de 15 cm. en el eje cráneo caudal y 3.9 cm. en el eje antero-posterior. Se observa discreta irregularidad y fragmentación de los bordes de la esternotomía en algunas zonas. El árbol tráqueo bronquial principal se observa permeable. No se observa foco de condensación. Finas bandas atelectásicas en las bases. Pequeño derrame pleural a izquierda. Pequeño derrame pericárdico posterior con discreto engrosamiento y realce de las hojas pericárdicas. IMPRESIÓ DIAGNÓSTICA: Imágenes compatibles con osteomelitis a nivel de la esternotomía, con colección líquida peri-esternal comprometiendo el espacio mediastínico pre-vascular.